Hallazgos: Examen técnicamente limitado por artefacto de movimiento respiratorio. Árbol traqueo bronquial principal permeable. Engrosamiento bronquial bilateral. Bronquiectasias bronquiectasia los lóbulos superiores, mayor derecha. No observo focos de condensación ni nódulos pulmonares mayores a 5 mm. Engrosamiento intersticial intralobulillar subpleural asociada a bronquiolectasias por tracción de distribución parcheada. No se observa panal. No se observa derrame pleural. Corazón levemente aumentado de tamaño. No se observa derrame pericárdico. Grandes vasos mediastínicos de calibre y trayecto conservados. Placas calcificadas aórticas y de arterias coronarias. Adenopatía paratraqueal derecha de 12 mm. Esqueleto torácico sin lesiones infiltrativas.
Impresión diagnóstica: No se observan focos de condensación Bronquiectasias superiores bilaterales. Algún hallazgos que sugieren fibrosis parcheada. Ateromatosis aórtica y de arterias coronarias.